Tomografía computada de tórax

Hallazgos:
Vía aérea principal permeable. No se observa focos de condensación. Patrón en mosaico pulmonar bilateral, con opacidades bilaterales en vidrio esmerilado de distribución en parche, asociadas a leve retículo y algunas bronquiectasias y bronquiolectasias por tracción, de predominio periférico, sin claro gradiente craneocaudal. No se observa panalización. No se observa nódulos pulmonares sospechosos. Nódulos bilaterales calcificados, el mayor en el lóbulo inferior izquierdo de 5 mm. No se observa derrame pleural. Grandes vasos mediastínicos de calibre conservado. Corazón de tamaño normal. Linfonodos mediastínicos de tamaño normal. Esqueleto torácico sin lesiones destructivas.

Impresión:
Sin evidencias de diseminación secundaria. Signos de enfermedad pulmonar difusa con elementos de fibrosis, con patrón inconsistente con UIP.